TC de tórax

Hallazgos:
Árbol traqueo-bronquial principal permeable. No se observan imágenes de condensación. Atelectasia subsegmentaria en segmento superior del lóbulo inferior derecho. No se observan nódulos mayores de 4 mm. Fino retículo subpleural bilateral, más marcado en los lóbulos inferiores, con leve predominio a derecha, sin un claro gradiente ápico-basal, con tenues opacidades en vidrio esmerilado en la base izquierda, sin hallazgos evidentes de fibrosis. Superficie pleural y pericárdica sin alteraciones. Grandes vasos mediastínicos de calibre trayecto normales. Corazón de tamaño normal. No se observan linfonodos mediastínicos ni hiliares aumentadas de tamaño. No se identifican masas ni adenopatías adyacentes a la clavícula izquierda. Nódulo hipodenso de 4 mm en el lóbulo tiroideo derecho. Cambios degenerativos de columna dorsolumbar.

Impresión:
Signos de enfermedad intersticial incipiente. Atelectasia subsegmentaria basal derecha. Se sugiere controlar.